TC de tórax
Descripción de hallazgos: Árbol tráqueo-bronquial principal permeable. Pulmones regularmente insuflados, sin imágenes de condensación. Areas de atenuación en vidrio esmerilado que pueden corresponder a fenómenos de redistribución vascular. Nódulo sólido de 3 mm, en segmento apicoposterior del LSI. No se observa derrame pleural. Linfonodos mediastínicos aumentados de tamaño en ventana aorto-pulmonar de hasta 11 mm, sin variaciones. Corazón aumentado de tamaño. Dilatación de la aorta ascendente que alcanza 55 mm y descendente de hasta 43 mm, con calcificaciones parietales. El tronco de la arteria pulmonar mide 33 mm. La aorta también se observa dilatada en la región visible del abdomen hasta 44 mm. Calcificaciones parietales aórticas en el cayado y aorta descendente. Calcificaciones en la válvula aórtica y arterias coronarias. Discreta cantidad de líquido pericárdico. Cálculos biliares calcificados. Imagen hipodensa redondeada, de 24 mm en polo superior del riñón derecho con aspecto de un quiste..
Impresión: Ateromatosis y dilatación de aorta torácica de predominio ascendente, sin variaciones. Dilatación de aorta abdominal. Cardiomegalia. Aumento de calibre de la arteria pulmonar. Valvulopatía aórtica. Nódulo apicoposterior del LSI, de naturaleza indeterminada. Colelitiasis.